TOMOGRAFÍA COMPUTADA DE TÓRAX

HALLAZGOS:
Árbol traqueo bronquial principal permeable. Pulmones adecuadamente insuflados, sin imágenes de condensación. Nódulos de 3 mm en segmento apicoposterior del lóbulo superior y de 3 y 4 mm en segmento basal posterior del lóbulo inferior a izquierda. Pequeño nódulo calcificado de 3 mm en segmento basal lateral del lóbulo inferior izquierdo, benigno. Superficie del pericardio sin alteraciones. Corazón de tamaño normal. Grandes vasos mediastínicos de trayecto y calibre normales. No se observan linfonodos mediastínicos aumentadas de tamaño. Esqueleto torácico sin lesiones de aspecto agresivo.

IMPRESIÓN DIAGNÓSTICA:
Pequeños nódulos pulmonares izquierdos de naturaleza indeterminada.